TC de tórax

Hallazgos:
Árbol tráqueo bronquial principal permeable. Bronquiectasias en lóbulo medio y língula con Impactación mucosa. Bandas parenquimatosas densas en ambos ápices pulmonares y lóbulo medio de aspecto cicatricial, sin cambios. No se observan focos de condensación ni nódulos sospechosos. Algunas pequeñas opacidades nodulares se observan de similar o de menor tamaño. Enfisema centrolobulillar y paraseptal, sin cambios. Superficies pleurales y pericardio sin alteraciones. No se identifican linfonodos mediastínicos aumentados de tamaño. Corazón de tamaño normal. Grandes vasos mediastínicos de calibre y trayecto habituales. Ateromatosis aórtica marginal. Aneurisma sacular del cayado aórtico de 8 mm, sin cambios. Esqueleto torácico sin lesiones infiltrativas. Reservorio de quimioterapia pectoral derecho con extremo distal de catéter en vena cava superior. Trombosis venosa crónica de la vena yugular interna derecha. Nódulo tiroideo derecho de 10 mm, sin cambios respecto a examen de 12/08/2016.

Impresión diagnóstica:
Nódulos pulmonares bilaterales de leve menor tamaño. Enfisema pulmonar leve, sin cambios. Aneurisma sacular del cayado aórtico sin cambios respecto a estudio previo.